Informe de TC de tórax

Hallazgos:
Árbol tráqueo bronquial principal permeable. Mínimo enfisema paraseptal bilateral. Nódulo pulmonar descrito en segmento lateral del lóbulo medio en examen previo sin cambios significativos de tamaño (5 mm, imagen 229). Nódulos calcificados pequeños (menores a 2 mm), en ambos campos pulmonares. No se observan imágenes de condensación. Superficies pleurales sin alteraciones. Corazón de tamaño normal. Grandes vasos mediastínicos de calibre y trayecto normal. Pequeñas placas de ateromas calcificadas en arco aórtico y origen de arteria subclavia izquierda. No se observa linfonodos mediastínicos aumentados de tamaño. Hernias diafragmáticas posteriores bilaterales, con contenido adiposo, informadas en examen previo, sin cambios significativos. Esqueleto torácico sin evidencias de lesiones traumáticas ni infiltrativas. Quistes hepáticos.

Impresión diagnóstica:
Leve enfisema pulmonar. Nódulo pulmonar en lóbulo medio, sin cambios significativos en relación a examen previo.